Informe de TC de tórax

Hallazgos:
Árbol tráqueo-bronquial principal permeable. Pulmones bien insuflados, sin imágenes de condensación. Dós nódulos en vidrio esmerilado en el segmento posterior del lóbulo superior derecho, uno paracisural de 10 mm con imágenes de broncograma en su interior(imagen 152) y otro periférico de 5 mm (imagen 102). Nódulo sólido de 7 mm en segmento superior del lóbulo inferior izquierdo (imagen 155). No se observa derrame pleural. Grandes vasos mediastínicos de trayecto y calibre normales. No se observa linfonodos mediastínicos aumentados de tamaño. Corazón de tamaño normal. Calcificaciones en arterias coronarias. Dos tornillos en aspecto posteromedial de cabeza humeral derecha.

Impresión:
Nódulos pulmonares bilaterales de naturaleza indeterminada, dos de ellos en vidrio esmerilado. Se sugiere control en 3 meses. Si persiste el nódulo en vidrio esmerilado de 10 mm, debe considerarse sospechoso de lesión neoplásica o de hiperplasia adenomatosa atípica. Ateromatosis cálcica de arterias coronarias.